ANTECEDENTES CLÍNICOS:
Fiebre, hepatomegalia.

HALLAZGOS:
Vía aérea principal permeable. No se observa focos de condensación ni nódulos pulmonares, tampoco derrame pleural. Grandes vasos mediastínicos permeables y de calibre normal. Corazón de tamaño normal, no se observa derrame pericárdico. Pequeños nódulos hipodensos tiroideos bilaterales. No se observa adenopatías. Leve dilatación del esófago distal, inespecífica. Sin lesiones óseas de carácter destructivo.

IMPRESIÓN DIAGNÓSTICA:
Nódulos tiroideos.